TC de tórax

Hallazgos:
Árbol traqueo-bronquial principal permeable. Significativo aumento de número y tamaño de las metástasis pulmonares, siendo actualmente incontables. Las de mayor tamaño corresponden a masas, dos adyacente a la cisura mayor izquierda, una con base pleural que compromete segmento apicoposterior del LSI y superior del LII que mide 73 x 65 x 50 mm (imagen 101) e impresiona comprometer espacio extrapleural respetando músculo intercostal y cortical costal adyacente, y otra más caudal de 30 x 20 mm (imagen 197), una tercera se ubica en segmento anterior y medial del LID de 44 x 38 mm, todas presentan realce heterogéneo con centro hipodenso de aspecto necrótico y se marginan e vidrio esmerilado. Los restantes corresponden a incontables nódulos que varían desde 2 a 23 mm. No se observa foco de condensación. Tampoco se identifica derrame pleural. Corazón de tamaño conservado. Grandes vasos mediastínicos sin alteraciones. Actualmente la adenopatía paratraqueal superior derecha mide 8 mm. No se observa otros linfonodos mediastínicos mayores de 10 mm. Esqueleto torácico sin lesiones agresivas evidentes. Hemangioma en T12. Reservorio de quimioterapia en región pectoral derecha con extremo distal del catéter en la vena cava superior.

Impresión:
Significativo aumento de número y tamaño de las metástasis pulmonares, algunas de aspecto necrótico. La masa izquierda de mayor tamaño impresiona comprometer el espacio extrapleural adyacente sin invadir músculos ni cortical costal. Menor tamaño de la adenopatía paratraqueal derecha.